Informe de TC de tórax
Hallazgos: Examen técnicamente adecuado, con buena opacificación de la arteria pulmonar y sus ramas principales. No se observan defectos de llene en el árbol arterial pulmonar compatibles con trombos. Tronco de la arteria pulmonar de 26 mm de diámetro. Cámaras cardiacas de tamaño conservado, con relación VD/VI < 1. Calcificaciones en vasos coronarios y en plano valvular aórtico. Grandes vasos mediastínicos de calibre y trayecto conservados. Placas ateromatosas parcialmente calcificadas en aorta y vasos supraaórticos. No se observan linfonodos mediastínicos mayores de 10 mm. Algunos linfonodos parcialmente calcificados mediastínicos. Linfonodos hiliares izquierdos, menores de 10mm. Pericardio sin alteraciones. No se observa derrame pleural. Árbol traqueo-bronquial principal permeable. Bronquiectasias quísticas del lóbulo inferior izquierdo, algunas con contenido y asociadas a focos de impactación mucosa. Bronquiectasia aislada en segmento basal posterior del lóbulo inferior derecho. No se observan focos de condensación. Nódulo de 4 mm en lóbulo medio (imagen 188). No se observan otros nódulos mayores de 4 mm. Nódulos calcificados, benignos. Atelectásicas bilaterales de predominio en língula y lóbulo inferior derecho. Esqueleto torácico sin lesiones de aspecto infiltrativo. Cambios degenerativos en columna dorsal.
Impresión: Examen sin evidencias de tromboembolismo pulmonar. Bronquiectasias quísticas del lóbulo inferior izquierdo. Ateromatosis aortocoronaria y de vasos supraaórticos. Nódulo pulmonar derecho, de naturaleza indeterminada.